Informe de TC de tórax

Hallazgos:
Arbol traqueobronquial permeable. Engrosamiento bronquial y bronquiolar bilateral. Bronquiectasias que se distribuyen predominantemente en lóbulo medio y língula, con tapones mucosos periféricos, asociado condensaciones con broncograma aéreo, en estos mismos sitios. Numerosas opacidades centrilobulillares bilaterales, la mayoría con morfología de árbol en brote en lóbulos superiores y lóbulo medio, mayor a derecha. No se observa derrame pleural. Cisura del lóbulo de la vena ácigos como variante normal. Resto de grandes vasos mediastínicos de calibre y trayecto normal. Calcificaciones parietales del tronco arterial braquiocefálico y aorta torácica. Corazón de tamaño normal. Derrame pericárdico leve. Adenopatías mediastínicas subaórticas y subcarinales de hasta 12 mm. No se observan lesiones óseas torácicas destructivas.

Impresión diagnóstica:
Focos de neumonia bilateral y signos de bronquiolitis infecciosa con compromiso predominante del lóbulo medio y língula. Considerar por su distribución, entre las posibles etiologías, micobacterias atípicas. Ateromatosis de aorta torácica y tronco arterial braquicefálico.